Descripción de hallazgos:
Se observa un patrón de atenuación en mosaico en ambos pulmones. Los cortes en expiración muestran áreas de atrapamiento aéreo. No se observa bronquiectasias. El árbol bronquial se observa permeable. La arteria pulmonar se observa dilatada, mide aproximadamente 4.5 cm. de diámetro. Aorta dilatada, la porción ascendente mide 4.9 cm. de diâmetro y la aorta descendente3,6 cm. Algunas placas cálcicas en sus paredes. Linfonodos mediastínicos paratraqueales y aortopulmonares. Cámaras cardíacas de tamaño normal.

Impresión:
Aneurisma aorta ascendente.